Hallazgos: Vía aérea principal permeable. Pequeñas bronquiolectasias en los segmentos basales posteriores de los lóbulos inferiores. Bronquiectasias cilíndricas y atelectasia parcial del segmento medial del lóbulo medio. Algunas densidades nodulares periféricas bilaterales, no mayores de 4 mm No se observa nódulos sospechosos. No se observa derrame pleural. Severa disminución de calibre de las venas yugulares internas, especialmente de la izquierda, así como de la vena innominada, esta última presenta contenido hipodenso que se extiende a la vena subclavia izquierda, a la vena cava superior y se insinúa en la aurícula derecha. Vena subclavia derecha y restantes segmento de la vena subclavia izquierda permeables. Presencia de circulación colateral venosa en el mediastino medio, hilio pulmonar izquierdo, región cervical inferior y pared toracoabdominal a izquierda. Tronco arterial pulmonar de calibre normal. No se observan trombos en sus ramas principales. Algunas placas de ateroma parcialmente calcificadas aórticas y en el origen de los troncos supraaórticos. Corazón de tamaño normal. No se observa derrame pericárdico. Calcificaciones coronarias. No se identifica adenopatías mediastínicas. Secuelas de fracturas costales bilaterales. No se observa lesiones óseas infiltrativas. Calcificaciones vasculares en brazo derecho. Leve dilatación de la vía biliar intrahepática central y extrahepática hasta 7 mm. Nódulo renal izquierda exofítico vascularizado de 12 mm.
Impresión: Signos de TVP braquiocefálica izquierda, con extensión a vena cava superior, de aspecto crónico, según lo descrito. Trombosis de aspecto crónico de venas yugulares internas. Bronquiectasias y atelectasia parcial del lóbulo medio. Ateromatosis aortocoronaria.